TC DE TÓRAX

HALLAZGOS:
Se logra adecuado contraste a nivel de arteria pulmonar y ramas segmentarias. No se observan defectos de llene sugerentes de trombos. Arteria pulmonar a nivel de la bifurcación de calibre normal., mide 21 mm. Grandes vasos mediastínicos de trayecto y calibre normal. Cámaras cardiacas de tamaño normal, sin desviación de septo y con relación VD/VI menor a 1. Masa pulmonar central sólida, que en comparación a examen previo ha aumentado en forma significativa de tamaño, contacta el pericardio, infiltra el mediastino, englobando la vena pulmonar superior y arteria interlobar izquierda, amputando la primera y disminuyendo de calibre la arteria pulmonar. Además amputa el bronquio fuente izquierdo, con atelectasia global del pulmón izquierdo Se asocia a engrosamiento pleural irregular que infiltra la cúpula frénica, con invasión transdiafragmática, sin evidente interfase con el bazo, con extensión a la pared torácica y lesiones costales líticas, con extenso derrame pleural loculado, que ha aumentado en forma significativa respecto a examen previo. Material espontáneamente denso en superficie pleural basal probablemente en el contexto de pleurodesis. Nódulo de 7 mm en segmento apical del LSD (previo 5 mm) No se observa linfonodos mediastínicos aumentados de tamaño. Hernia hiatal por deslizamiento con ascenso gástrico.

IMPRESIÓN:
Masa central pulmonar izquierda que ha aumentado de tamaño en forma significativa respecto a control previo, con extensión a mediastino. Engrosamiento pleural con invasión transdiafragmática, extensión a la pared torácica y lesiones costales líticas. Extenso derrame pleural loculado izquierdo, que ha aumentado respecto a estudio anterior. Nódulo pulmonar derecho, con aumento de tamaño respecto a estudio anterior.